Informe de TC de tórax
Hallazgos: Árbol tráqueo-bronquial principal permeable. Grandes vasos mediastínicos de trayecto y calibre normal. Pulmones bien insuflados, sin imágenes de condensación ni nódulos. No se observa derrame pleural. No se observa linfonodos mediastínicos ni hiliares aumentados de tamaño. Corazón de tamaño normal. Mediastino sin alteraciones.
Impresión: Examen sin hallazgos de significado patológicos.